Informe de TC de tórax
Hallazgos: Examen técnicamente limitado por adquisición espirativa y artefactos de movimiento. Árbol traqueo-bronquial principal permeable. Se ha retirado el tubo traqueal. Aislado foco de enfisema centrolobulillar. Derrame pleural bilateral de leve mayor cuantía, mayor a izquierda. Atelectasia de lóbulo inferior izquierdo y parcial de lóbulo inferior derecho. No se observan nódulos sospechosos. Corazón de tamaño normal.Pericardio sin alteraciones. Grandes vasos mediastínicos de trayecto y calibre normales. No se observan linfonodos mediastínicos aumentados de tamaño. Colección mediastínica posterior periesofágica distal de 102 x 44 x 98 mm en sus ejes transverso, anteroposterior y longitudinal respectivamente, de leve mayor tamaño. No se observa neumotórax. Esqueleto torácico sin lesiones traumáticas ni infiltrativas evidentes. Catéter venoso central derecho con extremo en vena cava superior. Sonda enteral con extremo distal infradiafragmático.
Impresión: Derrame pleural bilateral de leve mayor cuantía asociado a atelectasias pasivas de lóbulo inferior izquierdo y parcial de lóbulo inferior derecho. Colección mediastínica distal posterior de leve mayor tamaño.